Tomografía computada de tórax
Hallazgos: Examen técnicamente adecuado, con buena opacificación de la arteria pulmonar y sus ramas. No se observan defectos de llene en el árbol arterial pulmonar compatibles con trombos. Tronco de la arteria pulmonar de 33 mm de diámetro. Corazón aumentado de tamaño, con relación VD/VI < 1. Leve derrame pericárdico. Grandes vasos mediastínicos sin alteraciones. No se observa adenopatías hiliares ni mediastínicas. Leve derrame pleural bilateral, mayor a izquierda. Árbol traqueo-bronquial principal permeable. Atelectasia subsegmentaria basal izquierda. Múltiples pequeños focos de relleno alveolar, de predomino peribronquial y en lóbulos superiores, mayores a derecha, algunos nodulares. Esqueleto torácico sin lesiones traumáticas ni infiltrativas evidentes.
Impresión diagnóstica: Examen sin evidencias de tromboembolismo pulmonar. Focos de relleno alveolar de predominio peribronquial, bilaterales, que pueden estar en un contexto inflamatorio-infeccioso. Signos sugerentes de hipertensión pulmonar. Leve derrame pericárdico. Atelectasia subsegmentaria basal izquierda. Derrame pleural bilateral, mayor a izquierda.